Tomografía computada de tórax
Hallazgos: Tráquea y grandes bronquios permeables, con algunas secreciones en el lumen. No se observa focos de condensación. Persisten las finas atelectasias subsegmentarias en los lóbulos inferiores. El nódulo del segmento anterior LSD (imagen 96) ha aumentado levemente de tamaño respecto a estudio previo, mide 8 mm versus 6 mm. Nódulos del segmento basal lateral del LII (imagen 249) y cisural izquierdo (imagen 264) sin cambios. No han aparecido nuevos nódulos. Superficie pleural y pericardio sin alteraciones. Corazón de tamaño normal. Calcificaciones en las arterias coronarias. Grandes vasos mediastínicos de trayecto y calibre normales. Placas de ateroma calcificadas en la aorta torácica y abdominal y de la raíz de los vasos supra-aórticos. Ha aparecido una adenopatía hiliar derecha de 11 mm de diámetro menor y una adenopatía paracardíaca derecha de 6 mm. Una de las adenopatías paraesofágicas bajas, mide 12 mm versus 10 mm en el estudio previo, la segunda adenopatía mide 17 mm y no ha variado de tamaño. También ha aumentado de tamaño un linfonodo retrocrural derecho de 6 a 12 mm. Esqueleto torácico sin lesiones traumáticas ni infiltrativas evidentes.
Impresión diagnóstica: Aumento del tamaño del nódulo pulmonar del LSD. Aumento de número y tamaño de las adenopatías mediastínicas y aparición de adenopatía hiliar derecha.